Tomografía computada de tórax

Descripción de hallazgos:
Examen técnicamente adecuado, con buena opacificación de la arteria pulmonar y sus ramas. No se observan defectos de llene en el árbol arterial pulmonar compatibles con trombos. Tronco de la arteria pulmonar de 28 mm de diámetro. Cámaras cardiacas de tamaño conservado, con relación VD/VI < 1. Grandes vasos mediastínicos de trayecto y calibre conservados. Tenues placas de ateroma parcialmente calcificadas en aorta y en el origen de los vasos supraaórticos. No se observa linfonodos mediastínicos mayores a 10 mm. No se observa derrame pleural ni neumotórax. Superficies pleurales y pericardio sin alteraciones. Árbol traqueo-bronquial principal permeable. Atelectasias subsegmentarias basales posteriores Esqueleto torácico sin lesiones traumáticas ni infiltrativas. Espondilosis multisegmentaria Pequeña hernia Bochdalek izquierda, con contenido adiposo.

Impresión:
Examen sin evidencias de tromboembolismo pulmonar. Leve ateromatosis aórtica.